Tomografía computada de tórax
Hallazgos: Árbol traqueo-bronquial principal permeable. Insuflación pulmonar. Múltiples opacidades en vidrio esmerilado bilaterales, de distribución parcheada subpleural y focos redondeados peribroncovasculares, asociadas a un foco de condensación, con algunos signos de organización en el segmento basal posterior del lóbulo inferior derecho. No se identifican nódulos sospechosos. No se observa derrame pleural ni neumotórax. Corazón de tamaño normal, con calcificaciones coronarias y del plano valvular aórtico. No se observa derrame pericárdico. Grandes vasos mediastínicos de calibre normal. El tronco de la arteria pulmonar mide 26 mm. Ateromatosis aórtica y de vasos supraaórticos. Linfonodo paratraqueal inferior de hasta 7 mm. No se observan adenopatías mediastínicas. No se observan lesiones óseas de aspecto agresivo. Esteatosis hepática.
Impresión: Presencia de áreas en vidrio esmerilado periféricas bilaterales, algunos focos redondeadas peribroncovasculares y un foco de condensación en el lóbulo inferior derecho, con signos de organización. Hallazgos altamente sospechosos de neumonía COVID 19. Ateromatosis aorta coronaria y de vasos supraaórticos. Esteatosis hepática